TOMOGRAFÍA COMPUTADA DE TÓRAX

HALLAZGOS:
Árbol tráqueo-bronquial principal permeable. Engrosamiento leve de la pared bronquial. Leve dilatación bronquial cilíndrica en segmentos basales de lóbulos inferiores, lóbulo medio y língula. Pulmones sin imágenes de condensación. Banda atelectásica en LII. Opacidad lineal en el segmento apicoposterior del LSI de aspecto residual. Múltiples pequeños nódulos bilaterales menores de 3 mm, la mayoría calcificados. No se observa derrame pleural. Dilatación del tronco de la arteria pulmonar, mide 32 mm. La aorta ascendente mide 40 mm y la descendente 25 mm. Corazón de tamaño normal. Pericardio sin alteraciones. No se observan linfonodos mediastínicos aumentados de tamaño.

IMPRESIÓN:
Bronquiectasias basales bilaterales leves y leves cambios inflamatorios bronquiales. Aumento de calibre del tronco de la arteria pulmonar que puede estar en contexto de hipertensión pulmonar. Leve dilatación de aorta ascendente.